Informe de TC de tórax

Hallazgos:
Árbol traqueobronquial principal permeable. No han aparecido nódulos sospechosos ni imágenes de condensación. Superficies pleurales y pericárdica sin alteraciones. Corazón de tamaño normal. Calcificaciones en arterias coronarias. Grandes vasos mediastínicos de calibre y trayecto conservado. No se identifica linfonodos mediastínicos mayores de 10 mm. Esqueleto torácico sin lesiones agresivas.

Impresión:
No hay evidencia de diseminación intratorácica de primario conocido. Ateromatosis coronaria.